TC de tórax
Descripción de hallazgos: Se obtiene contraste adecuado de la arteria pulmonar y sus ramas. No se observa defecto de llene sugerente de trombo. Tronco de la arteria pulmonar de calibre normal (mide 22 mm). Relación ventrículo derecho- ventrículo izquierdo menor a 1. Aorta de trayecto y calibre normales. Placas calcificadas a nivel del arco y aorta descendente. Derrame pleural derecho de cuantía importante asociado a atelectasia y condensación global del lóbulo inferior de este lado. Condensación de segmentos basales del lóbulo inferior izquierdo. Tubo endotraqueal en posición adecuada. Línea venosa yugular derecha con su extremo distal orientado hacia vena subclavia. Signos de enfisema pulmonar centro-lobulillar.